TC DE TÓRAX

Antecedentes clínicos de Ca de mama y de colon. No se dispone de estudios previos para comparar. Hallazgos. Tráquea y bronquios permeables. Leve dilatación bronquial de los lóbulos inferiores. Ascenso de la cúpula diafragmática izquierda. Nódulo pulmonar de 6 mm en segmento anterior del lóbulo superior derecho (imagen 130). No se identifica áreas de condensación. No hay evidencias de derrame pleural. Corazón de tamaño normal. Arteria pulmonar y aorta de calibre normal. Adenopatías de hasta 11 mm paracardíacas derechas y paraesofágica. Pequeñas adenopatías en cadenas mamarias internas de hasta 5 mm. Pequeña hernia hiatal por deslizamiento. Nódulo mamario sólido derecho de 10 mm en el cuadrante superoexterno. No se identifica lesiones óseas destructivas. Cambios degenerativos de la columna dorsal.

IMPRESIÓN:
Nódulo pulmonar en lóbulo superior derecho, de naturaleza indeterminada. Adenopatías mediastínicas y en cadenas mamarias internas. Nódulo mamario derecho. Pequeña hernia hiatal.